Informe de TC de tórax
Hallazgos: Árbol tráqueo-bronquial principal permeable. Grandes vasos mediastínicos de trayecto y calibre normal. Calcificaciones parietales aorticas Pulmones bien insuflados, sin imágenes de condensación. Opacidades reticulares y en vidrio esmerilado periférico y de predominio basal, no se observa panalización, algunas bronquiolectasias en los lóbulos inferiores y língula. De similares características que en examen previo. Nódulo sólido de 5mm subpleural, en segmento medial del lóbulo medio, sin cambios significativos con respecto a estudio previo. No se observa derrame pleural. Linfonodo para traqueal izquierdo aumentado de tamaño, mide 10 mm en su eje menor y no ha variado. No se observa derrame pleural. Corazón de tamaño normal. Cambios degenerativos de la columna dorsal.
Impresión: Enfermedad pulmonar instersticial difusa, con escasos elementos de fibrosis, de predominio basal, sin cambios con repecto a estudio previo. Adenopatías mediastínicas.